TC de tórax
Descripción de hallazgos: Árbol traqueo-bronquial principal permeable. No han aparecido imágenes de condensación ni nódulos pulmonares sospechosos. Superficies pleurales y pericardio sin alteraciones. Corazón de tamaño normal. Grandes vasos mediastínicos de calibre conservado. Dilatación de arterias bronquiales de hasta 3 mm, sin cambios. No se observa adenopatías mediastínicas, hiliares ni axilares. Reservorio de quimioterapia en región pectoral derecha con extremo distal en vena cava superior. Pequeña hernia hiatal. Esqueleto torácico sin lesiones óseas de aspecto agresivo. Espondilosis dorsal.
Impresión diagnóstica: Examen sin evidencias de diseminación torácica.